Informe de TC de tórax
Hallazgos: Arteria pulmonar adecuadamente contrastada, de calibre normal, mide 2.4 cm. No se observan defectos de llene sugerentes de tromboembolismo pulmonar. Aorta permeable, de calibre conservado. Corazón de tamaño normal. Relación VD-VI menor de 1. Tráquea y bronquios principales permeables. Extensa condensación que compromete los segmentos apical y posterior del lóbulo superior derecho. Se observan además algunos nódulos pulmonares derechos no calcificados, el mayor de ellos de 4 mm en el segmento anterior del lóbulo superior derecho. No se observa derrame pleural ni neumotórax.
Impresión: Extenso foco de condensación en lóbulo superior derecho. Pequeños nódulos pulmonares derechos de naturaleza indeterminada.